Informe de TC de tórax

Hallazgos:
Examen limitado por artefacto de movimiento respiratorio y adquisición en espiración. Buena opacificación de la arteria pulmonar y sus ramas. No se observan defectos de llene en el árbol arterial pulmonar compatibles con trombos. Tronco de la arteria pulmonar de 29 mm de diámetro. Corazón aumentado de tamaño, con relación VD/VI < 1. Restantes vasos mediastínicos sin alteraciones. No se observa linfonodos mediastínicos aumentados de tamaño. Superficies pleurales y pericardio sin alteraciones. Derrame pleural laminar izquierdo. Árbol traqueo-bronquial principal permeable. Tubo traqueal a 26 mm de la carina. Los focos de condensación y atelectasia de los lóbulos inferiores no muestra cambios significativos. Se han agregado focos de relleno alveolar de distribución en parche en los lóbulos superiores. Esqueleto torácico sin lesiones traumáticas ni infiltrativas evidentes. Catéteres centrales bilaterales con extremos en vena cava superior. Sonda enteral avanzada a abdomen.

Impresión diagnóstica:
Examen sin evidencias de tromboembolismo pulmonar. Aumento del compromiso alveolar multifocal bilateral.